INFORME DE TC DE TÓRAX

HALLAZGOS:
Artefacto de movimiento respiratorio, que degrada la calidad del estudio. Árbol traqueo-bronquial principal permeable. Leve engrosamiento bilateral de las paredes bronquiales. No se observan imágenes de condensación ni nódulos sospechosos. Tenues opacidades en vidrio esmerilado peribroncovasculares en los segmentos posterior del lóbulo superior derecho y lateral del lóbulo medio, con algunas densidades centrolobulillares mal definidas. Derrame pleural laminar izquierdo. Corazón de tamaño conservado. Grandes vasos mediastínicos de trayecto y calibre normal. Ateromatosis cálcica aortocoronaria y ramas supraaórticas. No se observan linfonodos mediastínicos aumentados de tamaño. Esqueleto torácico sin evidencias de lesión ósea destructiva. Nódulos tiroideos hipodensos bilaterales de hasta 10 mm.

IMPRESIÓN:
Mínimas opacidades en vidrio esmerilado y centrolobulillares derechas, posiblemente de origen inflamatorio. Derrame pleural laminar izquierdo. Ateromatosis aorto-coronaria. Nódulos tiroideos bilaterales.